Informe de TC de tórax

Descripción de hallazgos:
Tubo endotraqueal adecuadamente posicionado. Línea venosa yugular derecha con su extremo distal en vena cava superior, sin cambios. Colección mediastínica anterior en regresión. Ya no se observa neumomediastino. Dos drenajes pleurales derechos en situación paramediastínica anterior y paramediastínica posterior apical. Disminución del derrame pleural derecho encapsulado en situación posterior y medial, con tubo de drenaje bien posicionado. Persisten escasas burbujas de gas en cavidad pleural derecha. Disminución del derrame pleural izquierdo, actualmente de leve cuantía, persistiendo algunos lóculos en el aspecto posterior y escaso componente intracisural. Los focos de condensación de ambos lóbulos inferiores se mantienen sin cambios significativos. Leve mayor expansión pulmonar en relación a las zonas de derrame encapsulado. El resto del examen no muestran hallazgos significativos.

Impresión:
Signos de regresión de la colección mediastínica anterior. Disminución del derrame pleural encapsulado bilateral, ambos de leve cuantía, con re-expansión pulmonar parcial de los segmentos atelectásicos. Los focos de condensación se mantienen de similares características.